TC de tórax

Hallazgos:
Examen limitado parcialmente por artefacto de movimiento. Árbol traqueo-bronquial principal permeable. No se observa imágenes de condensación ni nódulos mayores de 5 mm. Moderado a severo derrame pleural derecho y moderado izquierdo, con atelectasia pasiva completa del lóbulo inferior derecho y parcial del lóbulo inferior izquierdo. No se identifican signos de loculación. Corazón de tamaño conservado. No se observa derrame pericárdico significativo. Grandes vasos mediastínicos de calibre y trayecto conservado. Múltiples adenopatías bilaterales en cadenas mamarias internas, hiliares y mediastínicas, estas últimas con tendencia a configurar conglomerados, las de mayor tamaño pericardiofrénicas de hasta 24 mm. También se identifican múltiples adenopatías retropectorales y axilares bilaterales, que también configuran conglomerados, el de mayor tamaño en región axilar izquierda que mide aproximadamente 30 x 43 mm. Adenopatías cervicales bilaterales inferiores de hasta 14 mm. Esqueleto torácico sin lesiones traumáticas ni infiltrativas evidentes.

Impresión:
Múltiples adenopatías intra y extra torácicas y cervicales bilaterales, que sugieren un trastorno linfoproliferativo. Derrame pleural bilateral moderado-severo a derecho y moderado izquierdo, con atelectasias pasivas bibasales.